TC de tórax

Descripción de hallazgos:
Tubo traqueal bien posicionado. Los pulmones presentan arquitectura conservada, sin imagen de condensación. Mínimo enfisema en lóbulos superiores, atelectasia pasiva compresiva parcial de segmentos basales de ambos lóbulos inferiores. Respecto a estudio previo no ha variado significativamente. Moderado derrame pleural bilateral, no se evidencia realce de hojas pleurales. Corazón aumentado de tamaño, stent en la arteria renal coronarias y DA circunfleja. Metaplasia adiposa reflejando infarto antiguo de la cara anterior del VI. Ateroma severo de la aorta torácica con placas de superficie marcadamente irregular, parcialmente calcificadas, en el arco, troncos supraaórticos y segmento descendente. Catéter venoso yugular bilateral, con extremo distal en vena cava superior. De adenosis a la por una vena periférica extremo superior derecha con extremo distal en vena cava superior. Adecuada permeabilidad de ambos troncos venosos y de la vena cava superior. No observo derrame pericárdico. Arteria pulmonar de calibre normal, no hay adenopatías mediastínicas.

Impresión:
Moderado derrame pleural bilateral asociado a atelectasia pasiva de segmento basal de lóbulos inferiores. Enfermedad coronaria, tratada con angioplastia, infarto antiguo de pared anterior. Ateroma severo de aorta torácica. Placas de alto riesgo en el arco y segmento descendente.